Tomografía computada de tórax

Hallazgos:
Se logra adecuada opacificación de las arterias pulmonares, la que presenta calibre normal. No se observan defectos de llene endoluminales sugerentes de tromboembolismo pulmonar. Grandes vasos mediastínicos de configuración habitual. No se observan linfonodos aumentados de tamaño en el mediastino. El parénquima pulmonar bien insuflado, sin focos de condensación pulmonar. Leve engrosamiento peribroncovascular central. Delgadas bandas atelectásicas bibasales. No se observan nódulos pulmonares. No hay evidencia de derrame pleural ni pericárdico. Corazón en tamaño límite superior, con signos de dilatación de la aurícula izquierda. En los cortes visualizados de abdomen se observa reflujo del medio de contraste hacia las venas hepáticas.

Impresión:
Examen negativo para tromboembolismo pulmonar actual. Dilatación de la aurícula izquierda, asociado a algunos signos de congestión pulmonar.